Tomografía computada de tórax
Descripción de hallazgos: Árbol traqueo bronquial principal permeable. Algunas opacidades reticulares en las porciones declive de ambos lóbulos inferiores, no visualizadas en estudio en prono, probablemente en contexto de hipoventilación. Nódulo en vidrio esmerilado de 6 mm en el segmento superior del lóbulo inferior derecho (imagen 135 del estudio en prono), sin cambios. Nódulo de 3 mm completamente calcificado, en el segmento inferior de la língula, adyacente a la cisura (imagen 71). No se observan focos de condensación. Superficies pleurales y pericardio sin alteraciones. Corazón de tamaño normal. Grandes vasos mediastínicos de calibre y trayecto normales. No se observan linfonodos mediastínicos aumentados de tamaño. Esqueleto torácico sin lesiones óseas traumáticas ni destructivas evidentes. Cambios degenerativos de la columna dorsal.
Impresión: Nódulo pulmonar derecho en vidrio esmerilado, sin cambios con respecto a estudio previo. Nódulo lingular calcificado benigno